Hallazgos:
Árbol tráqueo-bronquial principal permeable. Grandes vasos mediastínicos de trayecto y calibre normal. No se observa imágenes de condensación ni nódulos. Atelectasias subsegmentarias posterior del lóbulo superior derecho, basal posterior derecha y basal lateral izquierda. No se observa derrame pleural. No se observa linfonodos mediastínicos aumentados de tamaño. Corazón de tamaño normal.

Impresión:
Examen sin evidencia de adenopatías mediastínicas. Atelectasias subsegmentarias basales.